INFORME DE TC DE TÓRAX

DESCRIPCIÓN DE HALLAZGOS:
Disección áortica que compromete desde el origen de la aorta ascedente hasta la iliaca común izquierda. Las arterias tronco braquicefálico, carótida común izquierda y renal izquierda se originan del lumen falso. No se observan signos de rotura actual. Restantes grandes ramas aórticas originadas del lumen verdadero. La aorta ascendente se observa dilatada a nivel proximal, mide 57 mm a nivel del annulus aortico. No se observa derrame pericárdico ni pleural. Corazón de tamaño normal. Linfonodos mediastínicos de tamaño normal. Árbol tráqueo-bronquial principal permeable. En el segmento ápico posterior del LSI hay un foco de atenuación en vidrio esmerilado, inespecífico. En el segmento superior del LII se observa un discreto foco de fibrosis con bronquiolectasias.

IMPRESIÓN:
Disección aórtica tipo Standford A. Las arterias tronco braquicefálico, carótida común izquierda y renal izquierda se originan del lumen falso. No se observa signos de rotura actual. Dilatación aneursimática de aorta ascendente, compatible con ectasia anuloaórtica.. Foco de vidrio esmerilado del LSI, inespecífico, considerar etiología inflamatorio-infecciosa o hemorragia alveolar.